Tomografía computada de tórax
Descripción de hallazgos: Árbol traqueo-bronquial principal permeable. Pulmones adecuadamente insuflados, con opacidades en vidrio esmerilado periféricas de predominio en lóbulos inferiores, de distribución homogénea, confluentes y de mayor magnitud en la base izquierda, asociados a tenue patrón reticular subpleural bibasal, determinando bronquiectasias y bronquiolectasias por tracción. No se identifica panal. La extensión del compromiso impresiona al menos de un 20% del parénquima pulmonar. Tampoco se aprecian imágenes de condensación ni nódulos sospechosos. Pequeño nódulo de 3 mm en segmento lateral del lóbulo medio. No se observa derrame pleural. Engrosamiento pleural apical derecho, inespecífico. Corazón de tamaño normal. Grandes vasos mediastínicos de trayecto y calibre normales. No se observa linfonodos mediastínicos aumentados de tamaño. Presencia de tejido tímico en mediastino anterior, posiblemente por hiperplasia. Esqueleto torácico sin lesiones.
Impresión diagnóstica: Enfermedad pulmonar difusa con signos de fibrosis, sugerentes de patrón NSIP, posiblemente en contexto de enfermedad de base.